TC DE TÓRAX
HALLAZGOS: Examen técnicamente adecuado, con buena opacificación de la arteria pulmonar y sus ramas. No se observan defectos de llene en el árbol arterial pulmonar compatibles con trombos. Tronco de la arteria pulmonar de 24 mm de diámetro. Cámaras cardiacas de tamaño conservado, con relación VD/VI < 1. Leve derrame pericárdico, de similar cuantía. Grandes vasos mediastínicos sin cambios, persiste la disminución de calibre de la vena innominada y desarrollo de vasos colaterales en el hemitórax izquierdo. No se observan linfonodos mediastínicos aumentados de tamaño. Superficies pleurales y pericardio sin alteraciones. No se observa derrame pleural. Árbol traqueo-bronquial principal permeable, con engrosamiento difuso de sus paredes, sin cambios. Imagen quística en el segmento superior del lóbulo inferior izquierdo, sin variaciones. Opacidades centrolobulillares bilaterales, de discreta mayor cuantía que en estudio previo. Estabilidad de los pequeños focos de relleno alveolar en língula y LM. Esqueleto torácico sin lesiones.
IMPRESIÓN: Examen sin evidencias de tromboembolismo pulmonar. Discreta mayor magnitud de los signos de bronquiolitis infecciosa respecto a examen previo.